TC de tórax

Hallazgos:
Examen técnicamente adecuado, con buena opacificación de la arteria pulmonar y sus ramas. No se observan defectos de llene en el árbol arterial pulmonar compatibles con trombos. Tronco de la arteria pulmonar de 24 mm de diámetro. Cámaras cardiacas de tamaño aumentado, a expensas de las cavidades auriculares. Relación VD/VI < 1. Arco aórtico muestra Ateromatosis parcialmente calcificada. Trombosis de la arteria carótida común izquierda de aspecto crónico con carótida contralateral de calibre normal. Estenosis de 60% de origen ateromatoso de la arteria subclavia izquierda en su tercio distal. Resto de los grandes vasos mediastínicos sin alteraciones. No se observan linfonodos mediastínicos aumentados de tamaño. Derrame pleural con atelectasias pasivas bilaterales mayor a derecha. Pericardio sin alteraciones. Cambios postquirúrgicos de gastropexia asociado a una colección hidroaérea del mediastino posterior, periesofágica distal que mide 68 x 43 x 58 mm, colección líquida bilobulada del ligamento gastroesplénico de 97 x 61 mm, moderada cantidad de neumomediastino y escasa cantidad de neumoperitoneo. Árbol traqueo-bronquial principal permeable. Enfisema paraseptal biapical de cuantía leve. Nódulos centrolobulillares apicales izquierdos que pueden estar en contexto inflamatorio infeccioso. Enfisema de las partes blandas de la pared torácica anterior izquierda y cervical bilateral. Esqueleto torácico sin lesiones traumáticas ni infiltrativas evidentes. Incidentalmente se aprecia parcialmente imagen hipodensa redondeada cortical del riñón izquierdo de 18 mm, de aspecto quístico .

Impresión:
Examen sin evidencias de tromboembolismo pulmonar. Cambios postquirúrgicos de gastropexia asociado a una colección hidroaérea del mediastino posterior, periesofágica distal y colección líquida bilobulada del ligamento gastroesplénico. Neumomediastino de moderada cuantía y neumoperitoneo escaso. Nódulos centrolobulillares apicales izquierdos que pueden estar en contexto inflamatorio infeccioso. Trombosis de aspecto crónico de la arteria carótida izquierda y estenosis significativa de arteria subclavia izquierda. Derrame pleural y atelectasias bilaterales. Cardiomegalia